Hallazgos:
Examen limitado por artefacto de movimiento respiratorio. Vía aérea principal permeable. Extenso derrame pleural izquierdo, que determina atelectasia completa del lóbulo inferior y de parte de la língula. Leve derrame pleural derecho. No se observa nódulos pulmonares sospechosos. Grandes vasos mediastínicos permeables y de calibre conservado. Corazón de tamaño normal. Calcificaciones coronarias. No se observa derrame pericárdico. Linfonodos mediastínicos de tamaño normal. Linfonodos cervicales inferiores izquierdos de hasta 16 mm. Catéter subclavio izquierdo con extremo distal en aurícula derecha. Disminución de altura de la plataforma superior de T8.

Impresión:
Severo derrame pleural izquierdo y leve a derecha. Atelectasia del lóbulo inferior izquierdo. Ateromatosis coronaria. Adenopatías cervicales inferiores izquierdas.